TC DE TÓRAX
HALLAZGOS: Árbol tráqueo-bronquial principal permeable. Grandes vasos mediastínicos de trayecto y calibre normales. Pulmones sin imágenes de condensación. Pequeños nódulos pulmonares bilaterales menores de 4 mm. Nódulo poligonal de 8 mm en segmento lateral del LID con aspecto de linfonodo intrapulmonar. No se observa derrame pleural. No se observan linfonodos mediastínicos aumentados de tamaño. Corazón de tamaño normal.
IMPRESIÓN DIAGNÓSTICA: Examen sin hallazgos de significado patológico.